Tomografía computada de tórax
Descripción de hallazgos: Árbol tráqueo-bronquial principal permeable. Bronquiectasias en lóbulo superior derecho asociado a engrosamiento del intersticio peribroncovascular y algunas bandas atelectásicas en esa zona. Asociado a una disminución de volumen del resto de los lóbulos pulmonares y que posee un patrón en mosaico difuso que puede estar en el contexto de hipoinsuflación. No se identifican focos de condensación. No se identifican nódulos mayores de 4 mm. Derrame pleural bilateral de mayor cuantía a derecha asociado a atelectasias pasivas de los lóbulos inferiores. Corazón aumentado tamaño a expensas de VI. Discreto derrame pericárdico. Tronco de la arteria pulmonar de calibre normal, mide 28 mm. Grandes vasos mediastínicos de trayecto y calibre normal. Se identifican múltiples adenopatías , mediastínicas en todos los compartimentos e hiliares bilaterales, y algunas de ellas confluentes, de hasta 19 mm, las de mayor tamaño de la región subcarinal e hiliar derecha. También se observan adenopatías cervicales inferiores y axilares bilaterales deben mayor tamaño a la que presenta un diámetro de hasta 33 mm en su eje menor. Esqueleto torácico sin lesiones traumáticas ni infiltrativas evidentes. Nódulos mamarios bilaterales que puede corresponder también a adenopatías.
Impresión: Los hallazgos descritos son compatibles con trastorno linfoproliferativo. Bronquiectasias cilíndricas en lóbulo superior derecho. Derrame pleural leve mayor a derecha. Cardiomegalia. Discreto derrame pericárdico.